HALLAZGOS:
Árbol tráqueo-bronquial principal permeable. Pulmones bien insuflados, sin sombras de condensación. Área de aumento de la atenuación reticular y en vidrio esmerilado subpleural en el segmento latera del lóbulo medio, probablemente de aspecto cicatricial. Pequeños nodulos pulmonares calcificados bilaterales Escasas imágenes de enfisema centroacinar en ambos pulmones. No se observa derrame pleural. Linfonodos mediastínicos de hasta 6 mm en localizaciones pretraqueales y prevasculares. Corazón de tamaño normal. Grandes vasos mediastínicos de trayecto y calibre normal. Calcificaciones parietales aórticas.

IMPRESIÓN:
Foco de aumento de la atenuación subpleural del lóbulo medio de aspecto inespecifico. Pequeños nódulos pulmonares calcificados de aspecto benigno.